TOMOGRAFÍA COMPUTADA DE TÓRAX
HALLAZGOS: Tráquea y bronquios principales permeables, de calibre normal. Pulmones adecuadamente insuflados. Pequeña nodulo en vidrio esmerilado de 4 mm en el segmento basal lateral del lóbulo inferior derecho (imagen 210) . No se observa condensación, derrame pleural ni neumotórax. No se observa linfonodos mediastínicos mayores de 10 mm. Corazón de tamaño normal. Sin derrame pericárdico. Grandes vasos mediastínicos de trayecto y calibre normal. Esqueleto torácico sin lesiones infiltrativas ni traumáticas evidentes.
IMPRESIÓN DIAGNÓSTICA: Pequeño nódulo en vidrio esmerilado inespecífico en LID.